Informe de TC de tórax

Descripción de hallazgos:
Examen técnicamente adecuado, con buena opacificación de la arteria pulmonar y sus ramas. No se observan defectos de llene en el árbol arterial pulmonar compatibles con trombos. Tronco de la arteria pulmonar de 24 mm de diámetro. Cámaras cardiacas de tamaño conservado, con relación VD/VI < 1. Prótesis valvular aórtica. Grandes vasos mediastínicos de calibre y trayecto normales. No se observan linfonodos mediastínicos aumentados de tamaño. Pequeñas adenopatías epipericárdicas anteriores derechas de hasta 9 mm, inespecíficas. Ha disminuido derrame pleural izquierdo, actualmente de leve cuantía. Persiste leve derrame pleural derecho de similar cuantía. No se observa neumotórax. Ha aumentado el derrame pericárdico, actualmente de moderada cuantía, alcanza un espesor máximo de 16 mm. Electrodos epipericárdicos. Árbol traqueo-bronquial principal permeable. Pulmones disminuidos de volumen, con atelectasia parcial de ambos lóbulos inferiores y otras atelectasias subsegmentarias bilaterales. No se aprecia focos de condensación ni nódulos mayores de 6 mm. Discreto engrosamiento septal liso, como signo de congestión pulmonar. Alambres de esternorrafia continuos, en la línea media. Se ha retirado el catéter yugular derecho. Nódulos tiroideos bilaterales sin cambios.

Impresión:
Examen sin evidencias de tromboembolismo pulmonar. Aumento de derrame pericárdico, actualmente de moderada cuantía. Disminución del derrame pleural izquierdo, actualmente de leve cuantía en forma bilateral. Atelectasia parcial de los lóbulos pulmonares inferiores y subsegmentarias bilaterales.